Descripción de hallazgos: Árbol traqueobronquial principal permeable. Dilatación bronquial cilíndrica en segmento basal de los lóbulos inferiores. No se identifican focos de condesanción. Opacidad alargada mal definida en el lóbulo superior derecho, mide 7mm y se acompaña de 3 quistes aéreos de hasta 6 mm (Imagen 90), sin variaciones Nódulo en segmento lateral del lóbulo medio, mide 4 mm, en el segmento lingular inferior de 4 mm y basal lateral izquierdo de 6 mm (imágenes 181, 234 y 215 respectivamente). Discreto retículo bibasal posterior bilateral. No se identifica derrame pleural ni pericárdico. Corazón de tamaño normal. Algunas calcificaciones coronarias. Grandes vasos mediastínicos de trayecto y calibre normal con algunas placas ateromatosas del arco aórtico. No se identifican adenopatías mediastínicas ni hiliares. Prominencia del lóbulo hepático izquierdo. Lesión calcificada en el segmento hepático VI. Acuñamiento anterior del cuerpo vertebral de L1, compatible con fractura por aplastamiento, con desplazamiento del muro posterior al canal raquídeo.
Impresión: Pequeños nódulos pulmonares inespecíficos sin cambios al comparar con estudio previo. Bronquiectasias cilíndricas basales. Fractura por aplastamiento de L1.